HALLAZGOS: Árbol traqueo-bronquial principal permeable. Atelectasias retractiles en los segmentos basales de ambos lóbulos inferiores, segmento anterior del lóbulo superior derecho, LM y língula . Derrame pleural laminar a derecha. Corazón de tamaño normal. Pericardio fino. Grandes vasos mediastínicos de trayecto y calibre normales. No se observan linfonodos mediastínicos aumentados de tamaño. No se observa lesiones óseas traumaticas ni destructivas.
IMPRESIÓN DIAGNÓSTICA: Sin evidencia de diseminación torácica. Atelectasias bilaterales de predominio basal. Derrame pleural laminar a derecha.